Informe de TC de tórax

Descripción de hallazgos:
Árbol traqueo-bronquial principal permeable. Atelectasia parcial en segmentos basales del lóbulo inferior izquierdo lóbulo. Pequeños nódulos pulmonares sólidos no mayores de 3 mm. (Imagen 87, 90, 184, 216, 258). Llinfonodos cisurales bilaterales. Derrame pleural marginal izquierdo. Corazón con aumento del tamaño de ambas aurículas. Leve cantidad líquido pericárdico. Aorta torácica de trayecto normal. Tronco de la arteria pulmonar de calibre conservado.. Aorta ascendente mide 40 mm de diámetro. No se observan linfonodos mediastínicos aumentados de tamaño. Esqueleto torácico sin lesiones traumáticas ni infiltrativas evidentes.

Impresión:
Pequeños nódulos pulmonares bilaterales inespecíficos. Atelectasia parcial del lóbulo inferior izquierdo. Derrame pleural marginal izquierdo. Cardiomegalia a expensas de las aurículas.